INFORME DE TC DE TÓRAX

HALLAZGOS:
Tráquea y bronquios principales permeables. Engrosamiento parietal de bronquios segmentarios en ambos campos pulmonares con leve dilatación cilíndrica en língula y lóbulo medio. Enfisema pulmonar centrolubulillar y paraseptal predominantemente en los lóbulos superiores, con una pequeña bula subpleural medial en el lóbulo medio, de 22 mm. No se observan focos de condensación ni nódulos. Aumento de atenuación en vidrio esmerilado bilateral de distribución parcheada. Grandes vasos mediastínicos de trayecto y calibre normales. La arteria pulmonar mide 21 mm. Escasas calcificaciones parietales aórticas. No se observa derrame pleural. No se observan adenopatías mediastínicos, hiliares ni parietales. Corazón de tamaño normal. No hay derrame pericárdico.

IMPRESIÓN:
Enfisema pulmonar. Signos sugerentes de neumonia intersticial descamativa. Leve dilatación bronquial cilíndrica aislada en língula y en lóbulo medio. Ateromatosis aórtica.